Hallazgos:
Banda de aspecto cicatricial en lóbulo superior derecho. Nódulo de 3 mm. en segmento lateral del lóbulo medio. Nódulo de 3 mm. en el segmento basal lateral del lóbulo inferior derecho. Nódulo de 3 y 4 mm. en el segmento basal posterior del lóbulo inferior izquierdo. No se observan focos de condensación. Grandes vasos de trayecto y calibre conservado. Arterio-esclerosis aórtica. Corazón de tamaño normal. Pericardio sin alteraciones. Linfonodos hiliares y mediastínicos normales.

Impresión diagnóstica:
Pequeños nódulos pulmonares de 4 mm. o menos, de naturaleza indeterminada.